HALLAZGOS: Árbol tráqueo-bronquial principal permeable. No observo nodulos pulmonares sospechosos. Bandas parenquimatosas de condensación parcial en lóbulo medio y língula, asociada a disminución de volumen y distorsión luminar de bronquios segmentarios, areas de broncoestenosis. Áreas de atrapamiento aéreo bilaterales. Opacidades lineales bilaterales supleurales, algunas retractiles, de aspecto secuelar, asociado a nódulos calcificados, el de mayor tamaño se ubica en el segmento posterior del LSD, mide 2 cm. No se observa derrame pleural. No se observa linfonodos mediastínicos aumentados de tamaño, algunos calcificados. Corazón de tamaño normal. Grandes vasos mediastínicos de trayecto y calibre normal. Ateromatosis aortica con placa polipoidea no calcificada de ateroma en el tercio medio del cayado aórtico de 10 mm de espesor y superficie irregular. Calcificaciones parietales en arterias coronarias. Sonda enteral con extremo distal en fondo gástrico ascendido. Hernia hiatal por delizamiento.
IMPRESIÓN DIAGNÓSTICA: Examen sin signos de diseminación de primario conocido. Alteración difusa de la via aerea, asociada a atelectasia lobar cicatrizal del LM y extensas areas de atropamiento aereo. Múltiples nódulos calcificados de aspecto secuelar. Ateromatosis aortica con placa de alto riego. Ateromatosis calcica de arterias coronarias. Hernia hiatal.